Tomografía computada de tórax

Descripción de hallazgos:
Tráquea y bronquios principales permeables, de calibre normal. Parénquima pulmonar de estructura normal sin focos de condensación ni nódulos pulmonares mayores de 3 mm. Quiste enfisematoso de 9mm en el segmento basal medial del lóbulo inferior izquierdo. No se observa derrame pleural. Grandes vasos de trayecto y calibre normales. Calcificacion leve de aorta toracica. Corazón de tamaño normal. Pericardio sin alteraciones. Adenopatía paratraqueal derecha cervical inferior de 15mm. Cambios degenerativos discovertebrales dorsales.

Impresión diagnóstica:
Adenopatía cervical inferior.